Informe de TC de tórax

Hallazgos:
Árbol traqueo-bronquial principal permeable. Pulmones adecuadamente insuflados, sin imágenes de condensación ni nódulos sospechosos. Nódulo sólido subpleural de 5 mm en el segmento lateral del LM, sin cambios respecto a TC abdomen de noviembre de 2017. Reticulaciones subpleurales periosteofíticas basales posteriores del LID. Leve enfisema paraseptal. Superficies pleurales y pericardio sin alteraciones. Corazón de tamaño normal. Grandes vasos mediastínicos de trayecto y calibre normales. No se observan linfonodos mediastínicos aumentados de tamaño. Nódulo tiroideo hipodenso de 10 mm a derecha. No se observa lesiones óseas destructivas ni infiltrativas.

Impresión:
Nódulo subpleural del LM, estable. Leve enfisema pulmonar. Nódulo tiroideo derecho.